Hallazgos:
Artefacto de movimiento e hipoventilación. Tráquea permeable, con contenido en porción declive de bronquios fuentes y segmentarios bilaterales. Engrosamiento bronquial difuso bilateral e imágenes de impactación mucosa de la vía aérea. Extensos focos de condensación y de relleno alveolar multifocales, opacidades en vidrio esmerilado bilateral y algunos nódulos centrolobulillares, con mayor compromiso del campo pulmonar derecho, en particular en el lóbulo superior y lóbulo medio. Pequeño foco de condensación basal posterior izquierdo, que muestra una imagen aérea central, que impresiona corresponder a broncograma. También hacia la región apical derecha se identifican algunas imágenes quísticas aéreas adyacentes a los focos de condensación. No se observa derrame pleural ni pericárdico. Corazón de tamaño normal. Grandes vasos mediastínicos de calibre conservado. Adenopatías hiliares bilaterales de hasta 11 mm. No identifico otros linfonodos mediastínicos aumentados de tamaño en este estudio no contrastado. Severa desviación escoliótica de la columna dorsolumbar. No identifico lesiones óseas agresivas evidentes en esqueleto torácico. Sonda enteral cursando por esófago, con extremo distal infradiafragmático.

Impresión:
Extensas imágenes de condensación y relleno alveolar multifocales de aspecto inflamatorio infeccioso. Signos de ocupación parcial por contenido líquido - mucoso en bronquios fuentes y segmentarios. Adenopatías hiliares bilaterales.